DESCRIPCIÓN DE HALLAZGOS: Examen técnicamente adecuado, con buena opacificación de la arteria pulmonar y sus ramas. En este estudio no se observa aparición de defectos de llene en el árbol arterial pulmonar compatibles con trombos. Vía aérea principal permeable. Mayor compromiso pulmonar bilateral, con aumento de la extensión de los focos parcheados de vidrio esmerilado y del engrosamiento septal, con patrón en “empedrado”. Aparición de leve derrame pleural bilateral, sin signos de loculación. Corazón de tamaño normal. No se identifica derrame pericárdico. Grandes vasos mediastínicos de calibre normal. Mínima ateromatosis aórtica. Adenopatía paratraqueal superior derecha de 11 mm. Esqueleto torácico sin lesiones traumáticas ni destructivas.
IMPRESIÓN DIAGNÓSTICA: Examen sin evidencia de tromboembolismo pulmonar. Neumonía multifocal, con mayor extensión del compromiso pulmonar y aparición de leve derrame pleural bilateral. Adenopatía mediastínica, posiblemente reactiva. Resto del estudio sin cambios significativos.